Tomografía computada de tórax
Hallazgos: Tráquea y bronquios principales permeables. No se observan focos de condensación ni nódulos mayores a 4 mm. en este examen. Leve enfisema pulmonar. Algunas opacidades en vidrio esmerilado, mal definidas en ambos campos pulmonares de predominio hacia los ápices. Derrame pleural bilateral de mayor cuantía a izquierda asociado a atelectasias pasivas parciales del lóbulo inferior izquierdo. Bandas densas bibasales, reflejando fenómenos atelectásicos subsegmentarios. Se identifica marcado flujo del medio de contraste en relación a los vasos pericardiofrénico y colaterales venosas mediastínicas. El catéter venoso central izquierdo con vía de ingreso yugular izquierda con su extremo distal en relación a una de estas venas, aparentemente la pericardiofrenica. Corazón de tamaño conservado. Grandes vasos mediastínicos de trayecto y calibre habituales. El tronco de la arteria pulmonar mide 27 mm. y la aorta ascendente mide 32 mm. Pericardio sin alteraciones. No se identifican linfonodos mayores a 10 mm. No se observan lesiones óseas destructivas en este examen. Catéter de diálisis con vía de ingreso yugular derecha con su extremo distal a nivel de la aurícula ipsilateral. Neumoperitoneo.
Impresión: Derrame pleural bilateral asociado a atelectasias pasivas subsegmentarias del lóbulo inferior izquierdo. Mal posicionamiento de catéter venoso central izquierdo. Imágenes en vidrio esmerilado bilaterales, inespecífico.